TC DE TÓRAX

ANTECEDENTES CLÍNICOS:
Timoma operado. Se compara con tomografía de octubre de 1016

HALLAZGOS:
Tráquea y bronquios permeables, de calibre conservado. No se observan focos de condensación o nódulos sospechosos. Ascenso del hemidiafragma izquierdo. Atelectasia pasiva en el lóbulo inferior izquierdo y língula. No se observa derrame pleural. Aorta torácica y arteria pulmonar de trayecto y calibre conservado. Corazón de tamaño normal. No se observan adenopatías hiliares o mediastínicas. Cambios quirúrgicos en el mediastino Se observa una lesión mediastínica en relación a los troncos supraaórticos y a las cavidades izquierdas de similares características a lo observado en tomografía del año anterior, que no muestra signos de infiltración de estructuras adyacentes ni compresión. Estructura ósea sin lesiones destructivas o infiltrativas. Suturas metálicas esternales bien alineadas.

IMPRESIÓN:
Timoma operado. Lesión mediastínica residual sin cambios. Ascenso del hemidiafragma izquierdo y atelectasia pasiva basal izquierda.